Tomografía computada de tórax

Hallazgos:
Adecuada expansión de ambos campos pulmonares. Aumento de la densidad del parénquima pulmonar con patrón en vidrio esmerilado, de distribución preferentemente periférica, sin claro predominio el eje cráneo caudal y sin elementos categóricos de fibrosis (ausencia de panal). Nódulo de 6 mm diámetro adosado a la cisura menor. Nódulo de 5 mm, de aspecto sólido, en el segmento basal anterior del lobulo inferior derecho. Nódulo calcificado de 2 mm en el segmento póstero-basal del lóbulo inferior izquierdo. Los cortes en espiración no demuestran zonas de atrapamiento. No se observan focos de condensación ni masas. Linfonodos aumentados de tamaño en ventana aortopulmonar. Persistencia de tejido tímico en mediastino anterior. Corazón y grandes vasos mediastínicos de características normales. Discreta dilatación esofágica sin una masa evidente. No se observa derrame pleural ni neumotórax.

Impresión diagnóstica:
Enfermedad pulmonar difusa en el contexto de su enfermedad de base, posiblemente NSIP celular por el predominio de vidrio esmerilado. Pequeños nódulos pulmonares de naturaleza indeterminada.